Tomografía computada de tórax
Hallazgos: En el territorio vascular pulmonar se observa ausencia de medio de contraste para las arterias del lóbulo medio y lóbulo inferior derecho, subsegmento apical del LSI, segmento posterior del LII. En los segmentos basales del lóbulo inferior izquierdo se observan defectos de llene lineales compatibles con trombos crónicos. También se observa un trombo lineal en arteria para el segmento apical del LSD y obstrucción parcial de arteria para el segmento anterior en ambos lóbulos superiores. Disminución del contraste en la vena pulmonar inferior y la vena para el lóbulo medio secundario a bajo flujo. El tronco de la arteria pulmonar principal mide 27 mm. Corazón de tamaño normal. Engrosamiento de la pared libre del ventrículo derecho. Aorta y grandes vasos supra aórticos de calibre y trayecto normal. Aumento de calibre de las arterias bronquiales. Linfonodos mediastínicos sin alteraciones. En tráquea y bronquios permeables de calibre normal. Opacidades en vidrio esmerilado de distribución peribronquial en el lóbulo inferior derecho y lóbulo medio que pueden corresponder a cambios inflamatorios. Disminución de volumen leve del lóbulo inferior derecho. No se observa derrame pleural.
Impresión diagnóstica: Tromboembolismo pulmonar crónico. Hipertrofia de arterias bronquiales. Hipertrofia de la pared del ventrículo derecho posiblemente por sobrecarga de presión en las cavidades derechas.